TOMOGRAFÍA COMPUTADA DE TÓRAX

HALLAZGOS:
Árbol traqueo-bronquial principal permeable. No se observan focos de condensación ni nódulos sospechosos. Superficies pleurales y pericardio sin alteraciones. Corazón de tamaño normal. Grandes vasos mediastínicos de trayecto y calibre conservado. No se observan las linfonodos mediastínicos ni hiliares mayores de 10 mm. Esqueleto torácico sin lesiones de aspecto infiltrativo. Imagen lítica de 5 mm y bordes escleróticos de aspecto no agresivo en arco posterior de la cuarta costilla izquierda. Leve aumento de tamaño de la glándula tiroides, con un nódulo de 5 mm en lóbulo izquierdo

IMPRESIÓN DIAGNÓSTICA:
Examen torácico sin hallazgos patológicos significativos. Nódulo tiroideo izquierdo.